Informe de TC de tórax

Descripción de hallazgos:
Defecto de llene lineal en la arteria interlobar derecha compatible con trombo. Se extiende hacia la rama para el segmento basal lateral del lóbulo inferior derecho. Otro defecto lineal se observa en la rama descendente de la arteria pulmonar izquierda con extensión hacia la arteria del segmento lingular. Cámaras cardiacas de tamaño normal. Relación ventrículo derecho-ventrículo izquierdo menor a uno. El tronco de la arteria pulmonar se observa de calibre normal. No observo focos de condensación. El árbol traqueobronquial principal se observa permeable.

Impresión:
Tromboembolismo pulmonar.